Tomografía computada de tórax
Hallazgos: No se observa defectos de llene sugerentes de trombos. Marcado aumento de calibre de la arteria pulmonar, mide aproximadamente 49 mm a nivel del tronco. Aorta permeable y de calibre normal. Ductus arterioso permeable de 4 mm de diámetro, de 3 mm de longitud, con similar diámetro del extremo aórtico y el pulmonar. Corazón aumentado de tamaño, con crecimiento de cavidades derechas. No se observa derrame pericárdico. Calcificaciones en arterias coronarias. Linfonodos mediastínicos e hiliares de tamaño normal. Vía aérea principal permeable. Algunas bronquiectasias cilíndricas en el lóbulo inferior derecho. No se observa imágenes de condensación. Patrón de atenuación en mosaico pulmonar bilateral. Nódulo pulmonar calcificado en el segmento lateral del lóbulo medio, benigno. Nódulos de 4 y 3 mm en segmentos basales laterales de los lóbulos inferiores. No se observa derrame pleural ni neumotórax. Pequeñas hernias diafragmáticas posteriores, con contenido adiposo.
Impresión diagnóstica: Ductus arterioso persistente. Signos de hipertensión pulmonar. Cardiomegalia con crecimiento de cavidades derechas. Pequeños nódulos pulmonares bilaterales de naturaleza indeterminada. Ateromatosis cálcica de arterias coronarias.